Informe de TC de tórax
Hallazgos: Tráquea y bronquios permeables, de calibre conservado. Parénquima pulmonar sin focos de condensación ni nódulos sospechosos. Superficies pleurales normales, sin derrame. Grandes vasos mediastínicos de trayecto y calibre conservados. Corazón de tamaño normal. No se observan linfonodos hiliares y mediastínicos aumentados de tamaño. Quiste en relación al tejido adiposo epi-pericárdico del mediastino anterior, sin cambios. No se observa lesiones óseas traumáticas ni destructivas.
Impresión diagnóstica: Examen sin hallazgos sugerentes de diseminación de su enfermedad en el tórax. Pequeño quiste mediastínico sin variaciones.